TOMOGRAFÍA COMPUTADA DE TÓRAX

DESCRIPCIÓN DE HALLAZGOS:
Árbol tráqueo-bronquial principal permeable. Arteria pulmonar aumentada de calibre, mide 31 mm, sin defectos de llene. Aorta permeable de calibre normal. Pulmones bien insuflados, sin condensaciones, pequeñas áreas de densidades reticulares en segmento anterior del lobulo superior derecho y en segmento basal posterior del lobulo inferior derecho de aspecto inespecifico. Nódulo subpleural de 4 mm a nivel del segmento superior del lobulo inferior izquierdo, de naturaleza indeterminada. No se observa derrame pleural. Corazón de tamaño normal. Gastrectomía total, con corchetes metálicos en esófago distal

IMPRESIÓN:
Nódulo pulmonar de aspecto inespecifico. Dilatacion de la arteria pulmonar que puede corresponder a signo de hipertensión pulmonar. Gastrectomia total